INFORME DE TC DE TÓRAX

HALLAZGOS:
Estenosis crítica de la vena cava superior, falta de representación de ambas venas yugulares internas, estenosis del tronco venoso izquierdo y formación de amplia red de colaterales venosas mediastínicas, la mayoría hacía el sistema ácigos. Catéter en vena cava inferior con extremo distal en aurícula derecha, en relación a la punta del catéter se reconoce un defecto del contraste consistente con trombo, que se adosa a las paredes de la aurícula y la orejuela derechas. Árbol traqueo-bronquial principal permeable. Nódulos de 3 mm en el lóbulo superior derecho (imagen 59, 79) y otro de 3 mm ubicado en el segmento apicoposterior de lóbulo superior izquierdo (imagen 82) sin cambios respecto a tomografía del año 2013. Bandas atelectásicas en lóbulo medio y bibasales. Superficies pleurales y pericardio sin alteraciones. Corazón de tamaño normal. Ateromatosis coronaria y del plano valvular aórtico. Ateromatosis mixta del arco aórtico, aorta descendente y origen de la subclavia izquierda. No observo adenopatías mediastínicas, hiliares ni axilares. Esqueleto torácico sin lesiones de aspecto agresivo.

IMPRESIÓN DIAGNÓSTICA:
Trombosis en la aurícula derecha en relación a la punta del catéter. Trombosis antigua no recanalizada de las venas yugulares internas. Trombosis antigua parcialmente recanalizada de tronco venoso izquierdo y vena cava superior Múltiples colaterales venosas mediastinicas. Ateromatosis aortocoronaria y del plano valvular aórtico.